TC de tórax
Hallazgos: Vía aérea principal permeable, con secreciones en el lumen de la tráquea superior. Neumotórax izquierdo de moderada cuantía, con moderada desviación de las estructuras de la línea media hacia contralateral. Tubo de drenaje pleural con su extremo distal en la región medial del espacio pleural, a nivel de la vena pulmonar superior izquierda. Parénquima de arquitectura normal, sin imágenes de condensación. Nódulo calcificado de 6 mm en segmento anterior del lóbulo superior izquierdo, benigno. Superficie pericárdica sin alteraciones. Corazón de tamaño normal. Grandes vasos de calibre normal. El tronco de la arteria pulmonar mide 19 mm y la aorta ascendente mide 34 mm. Calcificaciones parietales aórticas. No se observan linfonodos mediastínicos mayores a 10 mm, algunos se encuentran calcificados. Extenso enfisema de partes blandas en hemitórax izquierdo y cervical bilateral. Fracturas costales cabalgadas en porción lateral de 5ª, 6ª y 7ma costillas y en los arcos posteriores de la 9na y 10ma. Secuelas de fracturas costales anteriores derechas. Acuñamiento anterior de L1. Nódulo hipodenso tiroideo derecho de 5 mm. Hernia hiatal por deslizamiento, con ascenso del fondo gástrico al tórax. Moderada dilatación de vía biliar intrahepática izquierda y extrahepática hasta 8 mm. Quistes renales bilaterales.
Impresión: Neumotórax izquierdo moderado. Enfisema de partes blandas cervical y en hemitórax izquierdo moderado. Fracturas costales izquierdas según lo descrito. Hernia hiatal. Moderada dilatación de vía biliar intra y extrahepática.